TC DE TÓRAX
DESCRIPCIÓN DE HALLAZGOS: Tráquea y bronquios principales permeables de calibre normal. Parénquima pulmonar de estructura normal, sin focos de condensación. Nódulo en el segmento lateral del lóbulo medio de 6 mm de diámetro en vidrio esmerilado. Leve derrame pleural bilateral. Grandes vasos de trayecto normal. La aorta ascendente mide 40 mm y la descendente 30 mm de diámetro. Leve dilatación del tronco de la arteria pulmonar la cual mide 32 mm. Corazón aumentado de tamaño. Pericardio sin alteraciones. Algunos linfonodos mediastínicos todos menores de 10 mm. Alteración difusa de la estructura ósea de aspecto lítico. Fracturas vertebrales múltiples y costales. Lesión lítica y masa de partes blandas en la 9° costilla derecha de 5.9 x 4 cm. Otra lesión de similares características en T5 que compromete los elementos posteriores izquierdos y el canal raquideo. Nódulo sólido en la pared torácica adyacente a la columna de 1.9 cm. a la altura de T10. Se identifica una lesión focal hepática, con calcificación periférica ovalada, de 75 x 52 x 32 mm.
IMPRESIÓN: Mieloma múltiple con compromiso óseo difuso. Lesiones de aspecto agresivo en T5 y 9° costilla derecha, que con mayor probabilidad corresponden a plasmocitomas. Nódulo pulmonar derecho de naturaleza indeterminada. Leve derrame pleural bilateral. Cardiomegalia. Leve dilatación de la arteria pulmonar.